Tomografía computada de tórax

Descripción de hallazgos:
Se obtiene contraste adecuado de la arteria pulmonar y sus ramas. Tronco de la arteria pulmonar de calibre normal. Imágenes de trombo suboclusivos en ramas segmentarias de todos los lóbulos pulmonares y rama interlobar izquierda. Camaras cardiacas de tamano normal, relacion VD/VI menor a 1. No se observa focos de condensación. No se observa derrame pleural. Discreta dilatación de arterias bronquiales.